Hallazgos: Vía aérea principal permeable. No se observa foco de condensación. Escasos nódulos pulmonares bilaterales calcificados de hasta 3 mm. Opacidad en banda basal derecha de aspecto atelectásico. Superficies pleurales lisas. No se observa derrame pleural. Corazón de tamaño normal. Grandes vasos del mediastino de calibre normal, permeables. No se observan adenopatías mediastínicas. Esqueleto torácico sin lesiones destructivas.
Impresión: Foco de atelectasia basal derecha.